DESCRIPCIÓN DE HALLAZGOS: Árbol traqueo-bronquial principal permeable. Leve engrosamiento de las paredes bronquiales, en forma bilateral. Opacidades en vidrio esmerilado difusas bilaterales asociado a pequeños focos de relleno alveolar de predominio en ambos lóbulos inferiores de distribución peribroncovascular. No se observa derrame pleural. Pericardio sin alteraciones. Corazón de tamaño normal. Grandes vasos mediastínicos de trayecto y diámetro normales. Linfonodos mediastínicos discretamente prominentes, predominantemente a nivel para-aortico donde alcanzan hasta los 8 mm, sin alcanzar valores de adenopatía. Esqueleto torácico sin lesiones traumáticas ni infiltrativas evidentes.
IMPRESIÓN: Opacidades en vidrio esmerilado y pequeños focos de condensación bilaterales, inespecíficos, considerar como primera posibilidad un origen inflamatorio-infeccioso, otra etiología a considerar es reacción a drogas.